HALLAZGOS:
Vía aérea principal permeable. Tubo endotraqueal con extremo aproximadamente a 2 cm de la carina. Persiste derrame pleural derecho moderado de similar cuantía que en examen previo. Ha aparecido leve derrame pleural izquierdo. Focos de condensación atelectásicos de los lóbulos inferiores. Aorta permeable y de calibre conservado. Aumento de calibre del tronco de la arteria pulmonar, mide 33 mm. Cámaras cardíacas de tamaño conservado. No se observa linfonodos mediastínicos mayores de 10 mm. Catéter venoso yugular derecho con extremo insinuado en vena cava superior. Sonda enteral con extremo infradiafragmático.

IMPRESIÓN:
Moderado derrame pleural derecho de similar cuantía que en examen previo. Leve derrame pleural izquierdo de reciente aparición. Focos de condensación atelectásicos de lóbulos inferiores. Dilatación del tronco de la arteria pulmonar.